Descripción de hallazgos: Examen con artefacto de movimiento e hipoinsuflación, en estas condiciones. Examen técnicamente adecuado, con buena opacificación de la arteria pulmonar y sus ramas. No se observan defectos de llene en el árbol arterial pulmonar compatibles con trombos. Tronco de la arteria pulmonar de 28 mm de diámetro. Cámaras cardiacas de tamaño conservado, con relación VD/VI < 1. Ateromatosis coronaria. Grandes vasos mediastínicos de trayecto normales, permeables. Extensa ateromatosis aórtica y vasos supraaórticos. Adenopatías subcarinales de hasta 11 mm. Superficies pleurales y pericardio sin alteraciones. Árbol traqueo-bronquial principal permeable. Focos de vidrio esmerilado, asociado a condensación del segmento lingular superior y el lóbulo inferior izquierda. Mínimo enfisema centroacinar en lóbulos superiores. Esqueleto torácico sin lesiones aspecto agresivo. Pequeña hernia hiatal por deslizamiento. En las porciones visibles del abdomen, se identifica contenido vesicular con densidad cálcica, que pudiese corresponder a microlitiasis.
Impresión: Examen sin evidencias de tromboembolismo pulmonar. Focos de vidrio esmerilado, asociado a condensación en las regiones descritas, de aspecto inflamatorio-infeccioso. Los hallazgos descritos son considerados inespecíficos para neumonía COVID 19. Enfisema pulmonar. Extensa ateromatosis aortocoronaria y de vasos supraaórticos. Adenopatías mediastínicas, inespecíficas.